Tomografía computada de tórax
Hallazgos: Árbol traqueo-bronquial principal permeable. Pulmones adecuadamente insuflados, con múltiples focos de condensación periféricos y centrales, parcheados, la mayoría nodulares, rodeados de tenue vidrio esmerilado, en todos los lóbulos, los de mayor tamaño en el lóbulo superior derecho. Atelectasia segmentaria lingular. Derrame pleural laminar bilateral. Derrame pericárdico laminar. Corazón de tamaño normal. Calcificaciones coronarias, en aorta y troncos supraaórticos. Leve dilatación de la arteria pulmonar, mide 31 mm. No se observa linfonodos mediastínicos aumentados de tamaño. Hernia hiatal por deslizamiento. Sin lesiones óseas de carácter agresivo.
Impresión diagnóstica: Focos de condensación y nódulos pulmonares bilaterales, de aspecto inflamatorio - infeccioso, con patrón indeterminado para Covid 19. Derrame pleural y pericárdico laminar. Ateromatorisis aortica y coronaria. Leve dilatación de la arteria pulmonar. Hernia hiatal.